TC DE TÓRAX

HALLAZGOS:
Árbol tráqueo-bronquial principal permeable. No se observan focos de condensación ni nódulos pulmonares mayores a 4 mm. Atelectasia subsegmentaria en el lóbulo medio y língula. Superficies pleurales y pericardio sin alteraciones. Corazón de tamaño normal. Grandes vasos mediastínicos de calibre y trayecto normales. No se observan linfonodos hiliares ni mediastínicos mayores a 10 mm. Bocio leve. Incidentalmente, se observa esteatosis hepática, y varias lesiones focales hepáticas de distintos tamaño, la mayor de ellas de 20 mm. Colelitiasis

IMPRESIÓN DIAGNÓSTICA:
Tomografía computada de tórax sin hallazgos significativos. Esteatosis y lesiones focales hepáticas. Se sugiere estudio dirigido.